Informe de TC de tórax

Descripción de hallazgos:
Adecuada opacificación del tronco aórtico y vasos supraaórticos, sin identificar segmentos aneurismáticos, estenóticos ni flaps de disección. No se identifican defectos de llene del árbol arterial pulmonar sugerente de trombo. El tronco de la arteria pulmonar mide 32 mm. Resto de los grandes vasos mediastínicos de trayecto calibre normales. Cavidades cardíacas de tamaño normal, con relación VD / VI menor a 1. Imagen hipodensa en el septo interventricular cercano al ápex, inespecífico. Pleura y pericardio sin alteraciones. No se identifican linfonodos mediastínicos ni hiliares aumentados de tamaño. Traqueo-bronquial principal permeable. No se observan focos de condensación pulmonar. Nódulo pulmonar sólido de 6 mm en el segmento basal lateral del lóbulo inferior derecho (imagen 179). Nódulo de 3 mm en el segmento anterior del lóbulo superior derecho (imagen 131 sería 8) No se identifican lesiones óseas traumáticas ni de aspecto agresivo. En cortes visibles de abdomen, como variante anatómica se observa una vena renal izquierda circumaórtica.

Impresión diagnóstica:
Examen negativo para síndrome aórtico agudo. Dilatación del tronco arterial pulmonar, que puede estar en contexto de hipertensión pulmonar. Nódulos pulmonares derechos de naturaleza indeterminada. 1 o a